Tomografía computada de tórax

Descripción de hallazgos:
Árbol traqueo-bronquial principal permeable. No se observa focos de condensación ni nódulos sospechosos. Nódulo calcificado de 4 mm en la língula, benigno. Superficie pleural y pericárdica sin alteraciones. Corazón de tamaño normal. Grandes vasos mediastínicos de calibre conservado. Ateromatosis aórtica y de los vasos supraaórticos, predominando placas de ateroma no calcificadas, varias de superficie ulcerada en el arco y aorta descendente. No se observa linfonodos mediastínicos mayores de 10 mm. En el esqueleto torácico no se observa lesiones destructivas. Fractura antigua del arco anterior de la séptima costilla izquierda. Bocio difuso. Pequeña hernia hiatal por deslizamiento.

Impresión:
Ateromatosis aórtica, con placas hipodensas de alto riesgo en arco y aorta descendente. Bocio difuso. Hernia hiatal.